TOMOGRAFÍA COMPUTADA DE TÓRAX

HALLAZGOS:
Examen técnicamente adecuado, con buena opacificación de la arteria pulmonar y sus ramas. No se observan defectos de llene en el árbol arterial pulmonar compatibles con trombos. Tronco de la arteria pulmonar de 36 mm de diámetro. Relación VD/VI < 1. Ambos valores en rango normal. Grandes vasos mediastínicos sin alteraciones. Calcificaciones parietales aorticas. No se observan linfonodos mediastínicos aumentados de tamaño. Cardiomegalia, con hipertrofia de ventrículo izquierdo. Superficies pleurales y pericardio sin alteraciones. Árbol traqueo-bronquial principal permeable. Pulmones adecuadamente insuflados, sin imágenes de condensación ni nódulos. Enfisema centroacinar, de predominio en lóbulo superiores. Bandas atelectásicas bibasales.

IMPRESIÓN:
Examen sin evidencias de tromboembolismo pulmonar. Dilatación del tronco de la arteria pulmonar, sugerente de hipertensión pulmonar. Cardiomegalia. Enfisema pulmonar. Bandas atelectásicas bibasales.